TC de tórax

Hallazgos:
Examen limitado por artefacto de movimiento respiratorio. Árbol tráqueo-bronquial principal permeable. Pulmones hipo insuflados. Condensación de ambos lóbulos inferiores mayor a derecha. Derrame pleural bilateral de moderada cuantía. No se observa neumotórax. Calcificaciones parietales aórticas y coronarias. Linfonodos mediastínicos de tamaño dentro de limites normales. Corazón de tamaño en límite normal-superior, sin signos de derrame pericárdico. Sonda enteral con extremo distal dirigido al abdomen.

Impresión:
Derrame pleural bilateral asociado a condensación en ambos lóbulos inferiores. Ateromatosis cálcica aórtica y coronaria.